Tomografía computada de tórax

Antecedentes clínicos:
CA de colon etapa IV en tratamiento. Se cuenta con tomografía previa de marzo de 2017 para comparar.

Hallazgos:
Se han resuelto parcialmente las opacidades reticulares, focos de condensación y vidrio esmerilado basales que se observaban en el estudio previo. Persisten opacidades lineales gruesas en la base izquierda con leve vidrio esmerilado, leve vidrio esmerilado en la língula con dilatación bronquial y tenue vidrio esmerilado posterior basal derecho. No se han agregado focos de condensación ni nódulos sospechosos. Superficies pleurales normales, sin engrosamientos o derrame. Aorta torácica y arteria pulmonar de calibre conservado. Vía venosa en el tronco venoso braquiocefálico derecho. Corazón de tamaño normal. No se observan adenopatías hiliares o mediastínicas. Hernia hiatal por deslizamiento. Estructura ósea sin lesiones destructivas o infiltrativas.

Impresión:
Examen sin hallazgos sugerentes de diseminación en el tórax. Resolución de gran parte de las opacidades parenquimatosas visualizadas en estudio previo.